HALLAZGOS: Vía aérea principal permeable. Leve dilatación bronquial cilíndrica en los lóbulos inferiores. No se observa focos de condensación. Bandas atelectásicas bibasales. No se observa nódulos pulmonares de carácter sospechoso. Nódulo con calcificaciones gruesas en el segmento basal anterior del lóbulo inferior derecho, altamente sugerente de hamartoma. Otro nódulo calcificado en el segmento superior del lóbulo inferior derecho, benigno y sin cambios. No se observa derrame pleural. Grandes vasos mediastínicos permeables y de calibre conservado. Arteria pulmonar de calibre normal, sin embargo, hay dilatación de sus ramas principales, con amputación brusca hacia ramas segmentarias en los lóbulos inferiores. Imágenes lineales hipodensas en ramas segmentarias del lóbulo inferior derecho y del pulmón izquierdo, no oclusivas, concordante con tromboembolismo pulmonar crónico conocido. Dilatación de arterias bronquiales e intercostales hasta 3,2 mm. Disminución de calibre de la vena innominada, con desarrollo de colaterales venosas en la pared torácica a izquierda, como secuela de trombosis. Corazón con dilatación de las cámaras derechas. No se observa derrame pericárdico. No observo adenopatías. Algunos linfonodos mediastínicos calcificados. No se observan lesiones óseas destructivas. Gastrostomía, bien posicionada. Quiste exofítico renal derecho de aspecto simple. Colelitiasis.
IMPRESIÓN: Signos de tromboembolismo pulmonar crónico. Sin evidencia de diseminación secundaria. Algunas bronquiectasias bibasales. Colelitiasis.